TC de tórax
Hallazgos: Árbol tráqueo-bronquial principal permeable. Grandes vasos mediastínicos de trayecto y calibre normal. Pulmones bien insuflados. Opacidades en vidrio esmerilado y con base pleural, los de mayor tamaño se ubican en el segmento apical del LSD, de 8 mm y en los segmentos basal lateral y posterior del LII, de 6 mm. Nódulo de 4 mm en el segmento apical del LSD. Nódulo de 4 mm en el segmento basal lateral del LII. Nódulo de 4 mm en el segmento superior del LID. Este nódulo era visible en TAC de abdomen previo, era de mayor tamaño y estaba cavitado. Pequeños quistes pulmonares en el segmento apical del LID y lingular superior.de hasta 14 mm. Finas bandas subpleurales bibasales probablemente en el contexto de fenómenos de hipoventilación. No se observa derrame pleural. Linfonodo subcarinal de 12 mm y otros linfonodos mediastínicos de hasta 8 mm. Corazón de tamaño normal. Ateromatosis calcica aorta.
Impresión diagnóstica: Las opacidades periféricas en vidrio esmerilado y la evolución de uno de los nódulos del LID son compatibles con embolía séptica. Los otros nódulos descritos son indeterminados. Podrían estar en el mismo contexto. Se sugiere control Ateromatosis aortica.